Tomografía computada de tórax
Hallazgos: Examen técnicamente adecuado, con buena opacificación de la arteria pulmonar y sus ramas. No se observan defectos de llene en el árbol arterial pulmonar compatibles con trombos. Tronco de la arteria pulmonar de 26 mm de diámetro. Cámaras cardiacas de tamaño conservado, con relación VD/VI < 1. Grandes vasos mediastínicos sin alteraciones. Placas de ateroma calcificado en arco aórtico y aorta descendente. No se observan linfonodos mediastínicos aumentados de tamaño. Pericardio sin alteraciones. Leve derrame pleural bilateral mayor a derecha. Árbol traqueo-bronquial principal permeable. Atelectasias basales subsegmentarias mayores a derecha. Leve enfisema paraseptal de predominio de lóbulos superiores. No se observan imágenes de condensación ni nódulos. Esqueleto torácico sin lesiones.
Impresión diagnóstica: Examen sin evidencias de tromboembolismo pulmonar. Leve derrame pleural bilateral mayor a derecha, con atelectasias pasivas subsegmentarias basales posteriores. Enfisema paraseptal. Ateromatosis de la aorta.